Descripción de hallazgos:
Árbol tráqueo-bronquial principal permeable. Grandes vasos mediastínicos de trayecto y calibre normal. Calcificaciones parietales de la aorta y origen de subclavia izquierda. Pulmones hipoinsuflados, opacidades en vidrio esmerilado difusas bilaterales que podrían estar en relación a fenómenos hipoventilatorios por espiración. Condensación basal izquierda. Se mantienen nódulos pulmonares de igual tamaño con respecto a examen previo. Discreto crecimiento de las adenopatías pretraqueales derechas y de ventana aortopulmonar, con un centro hipodenso que pudiera corresponder a un componente necrotico. Corazón de tamaño normal. Derrame pleural izquierdo.

Impresión:
Nódulos pulmonares de similar tamaño con discreto aumento de tamaño de algunas adenopatías. Derrame pleural izquierdo asociada a condensación basal ipsilateral.